TC DE TÓRAX
HALLAZGOS: Arbol traqueo bronquial principal permeable. Pulmones sin imágenes de condensación ni nódulos. No se observa derrame pleural ni neumotórax. Grandes vasos mediastínicos de calibre normal. Aorta ascendente mide 30 mm y el tronco de la arteria pulmonar mide 20 mm. Corazón de tamaño normal. Linfonodos mediastínicos de tamaño normal. Esqueleto torácico sin alteraciones.
IMPRESIÓN: Examen sin hallazgos significativos.